INFORME DE TC DE TÓRAX
DESCRIPCIÓN DE HALLAZGOS: Árbol traqueo-bronquial principal permeable. Moderada progresión en número y extensión de los múltiples focos parcheados de opacidades en vidrio esmerilado que comprometen todos los segmentos pulmonares, lo que es más evidente hacia las bases pulmonares. Persisten los pequeños focos de condensación así como el engrosamiento de los septos en los segmentos basales de ambos lóbulos inferiores. Enfisema centrolobulillar en lóbulo superior izquierdo, con quistes enfisematosos algo agrupados. Se aprecia además algunos nódulos pulmonares sólidos adyacentes. El nódulo de mayor tamaño ubicado en el segmento apicoposterior de 8mm. Superficies pleurales y pericardio sin alteraciones. Corazón de tamaño normal. Grandes vasos mediastínicos de trayecto y calibre normales. No identifico linfonodos mediastínicos ni axilares mayores a 10 mm. Esqueleto torácico sin lesiones traumáticas ni infiltrativas evidentes. Cambios degenerativos de la columna dorsal.
IMPRESIÓN: Moderado aumento en la extensión de las opacidades pulmonares multifocales, con patrón compatible con neumonía Covid 19. Nódulos pulmonares izquierdos indeterminados y quistes enfisematosos algo agrupados,. Se sugiere controlar una vez resuelto el cuadro actual. Resto del estudio sin cambios significativos.